Descripción de hallazgos: Examen limitado por artefacto de movimiento y por adquisiciones en espiración. Árbol traqueo-bronquial principal permeable. Pulmones hipoinsuflados. No se observan imágenes de condensación ni nódulos. Finas bandas atelectásicas basales derechas. Superficies pleurales y pericardio sin alteraciones. Corazón de tamaño normal. Grandes vasos mediastínicos de trayecto y calibre normales. La aorta ascendente mide 36 mm y el tronco de la arteria pulmonar 29 mm. Algunas placas de ateroma calcificadas a nivel del arco aórtico. No se observan linfonodos mediastínicos aumentados de tamaño. Pequeños callos óseos de los arcos posteriores de la 7ma, 8va y 9na costillas izquierdas.
Impresión diagnóstica: Finas bandas atelectásicas basales derechas.